Informe de TC de tórax
Descripción de hallazgos: Árbol traqueobronquial principal permeable. Leve asimetría en las cuerdas vocales, con mayor grosor de la cuerda derecha. Áreas de vidrio esmerilado peribroncovasculares y periféricas, asociadas a bronquiectasias y bronquiolectasias por tracción, de distribución parcheada, con leve gradiente craneocaudal. No se identifica panal. Algunos nódulos pequeños calcificados periféricos bibasales, mayores a derecha, benignos. No se observa focos de condensación ni nódulos pulmonares de aspecto sospechoso. Leve enfisema pulmonar paraseptal. No se identifica derrame pleural. Corazón con leve dilatación de las cavidades derechas. Pericardio sin alteraciones. Dilatación de la arteria pulmonar, mide 33 mm. Ateromatosis aórtica, en el territorio de la arteria coronaria izquierda y troncos arteriales supraórticos. Catéter central de inserción periférica derecho con extremo distal insinuado en aurícula derecha. No se observan linfonodos mediastínicos aumentados de tamaño. Nódulo con densidad líquida ovalado bien delimitado, de 25 x 21 mm, sin alteraciones del tejido adiposo circundante. Pequeña hernia hiatal por deslizamiento. Esqueleto torácico sin lesiones de aspecto agresivo. Lesión focal hipodensa en cuerpo vertebral de T9, de bordes irregulares y trabéculas engrosadas en su espesor, compatible con hemangioma vertebral. Pequeño foco de enostosis en el arco posterior de la cuarta costilla derecha. Secuelas de fractura en costillas segunda a séptima anteriores derechas, segundo arco costal anterior a izquierda y cuerpo esternal. Cambios degenerativos de la columna dorsal. Lesión focal sólida masiforme de 11 x 10 cm que compromete gran parte del lóbulo hepático izquierdo. Otra pequeña lesión focal hepática de 13 mm hipodensa en el segmento IV a.
Impresión: Enfermedad pulmonar difusa con algunos elementos de fibrosis, con patrón no UIP. Dilatación de la arteria pulmonar y de las cavidades derechas, que puede corresponder a hipertensión pulmonar. Secuelas de fracturas costales y del cuerpo esternal. Ateromatosis aortocoronaria y surpaórtica. Lesión quística supraclavicular izquierda. Masa hepática izquierda, que se sugiere caracterizar con estudio contrastado.